HALLAZGOS: Árbol traqueo-bronquial principal permeable. Cánula de traqueostomía bien posicionada. Disminución de los focos de condensación en ambos campos pulmonares, más evidente en el lóbulo superior izquierdo, predominando el infiltrado en vidrio esmerilado difuso y el engrosamiento septal. Persiste atelectasia parcial del lóbulo inferior derecho. El lóbulo inferior izquierdo muestra mayor expansión, con atelectasias subsegmentarias. Disminución del derrame plaural izquierdo, actualmente laminar, con catéter drenaje en receso costofrénico posterior. Disminución del derrame pleural derecho, que actualmente es de cuantía leve, observándose un componente intracisural. Catéter de drenaje en la región pleural basal lateral derecha. Leve enfisema paraseptal bilateral de predominio en lobulos superiores, sin cambios. Corazón aumentado de tamaño. Ateromatosis coronaria. Prótesis valvular mitral. No se observa derrame pericárdico Grandes vasos mediastínicos de trayecto y calibre normales. Ateromatosis aórtica leve. Se observa oclusión proximal de la arteria subclavia izquierda, con flujo hacia distal desde la arteria vertebral, sin cambios. Puente aortocoronario desde la cara anterior de la aorta ascendente, ocluido a pocos centímetros de su origen, sin cambios con respecto a examen previo. Puente mamario interno derecho permeable. Disminución de la extensión de los defectos de llene en ambas venas yugulares internas con respecto a estudio previo. Aumento de tamaño de adenopatías paratraqueales y paraaórticas, de hasta 12 mm. Esqueleto torácico sin lesiones traumáticas ni infiltrativas evidentes. Suturas de esternotomía media. Dos sondas enterales, una con extremo distal a nivel diafragmático y otra a nivel infradiafragmático. Vías venosas centrales bilaterales con extremo distal en vena cava superior. Esternotomía, bien alineada. Electrodos epicárdicos.
IMPRESIÓN: Disminución de las condensaciones bilaterales. Vidrio esmerilado y engrosamiento septal difuso, que puede estar en contexto inflamatorio o congestivo. Disminución del derrame pleural bilateral, especialmente a izquierda. Adenopatías mediastínicas, de mayor tamaño que en estudio previo. Resto del examen sin variaciones significativas con respecto a estudio previo.